Tomografía computada de tórax

Descripción de hallazgos:
Oclusión del lumen del bronquio fuente izquierdo, por material endoluminal con densidad cercana a los líquidos, hallazgo asociado a atelectasia completa del pulmón izquierdo. En el campo pulmonar derecho se observa múltiples opacidades pequeñas mal delimitadas, periféricas, compatibles con pequeños focos de relleno alveolar. Hay derrame pleural bilateral de moderada cuantía, que a izquierda muestra acentuado engrosamiento nodular, de aspecto neoplásico, a derecha hay realce lineal fino. A nivel de mediastino se observan múltiples adenopatías confluentes en ubicación paratraqueal superior derecha, y engrosamiento mal delimitado de partes blandas perivertebral a nivel de la carina, que se extiende hacia la región periaórtica, de aspecto neoplásico. Aorta y arteria pulmonar permeables, de calibre normal. Corazón de tamaño normal. Derrame pericárdico laminar. En ventana ósea se advierten múltiples lesiones osteolíticas vertebrales en todos los cuerpos visibles, aplastamiento de la primera vértebra dorsal. Algunas imágenes osteolíticas aisladas de clavículas, costales y esternales. Catéter de hemodiálisis ingresando por vía yugular izquierda, con extremo distal a nivel de vena cava superior. Sonda enteral con extremo distal dirigido al abdomen.

Impresión:
Atelectasia obstructiva del pulmón izquierdo por ocupación del lumen del bronquio fuente izquierdo por material que impresiona corresponder a secreciones. Derrame pleural bilateral, con características de derrame neoplásico a izquierda y de exudado a derecha. Adenopatías mediastínicas y masa de aspecto neoplásico perivertebral y periaórtica. Múltiples lesiones óseas de predominio lítico en el esqueleto visible, aplastamiento de la primera vértebra dorsal.